Hallazgos:
Vía aérea principal permeable. Leve engrosamiento de las paredes bronquiales. Algunas bronquiectasias aisladas en los lóbulos inferiores. No se observa focos de condensación. Finas imágenes reticulares subpleurales pulmonares bilaterales de predominio basales. Nódulos calcificados de 2 mm en el segmentos lateral del lóbulo medio (imagen 230), superior del lóbulo inferior izquierdo (imagen 208) y basal posterior del lóbulo inferior izquierdo (imagen 251), benignos. No se observa nódulos mayores de 4 mm. No se observa focos de condensación. Superficies pleurales y pericardicas sin alteraciones. Corazón de tamaño normal. Calcificaciones coronarias. Grandes vasos mediastínicos de calibre y trayecto conservado. No se observan linfonodos mediastínicos aumentados de tamaño. Esqueleto torácico sin lesiones destructivas. Leve acuñamiento anterior de cuerpos vertebrales dorsales medios.

Impresión:
Sin evidencias de diseminación secundaria. Ateromatosis coronaria.